Informe de TC de tórax

Hallazgos:
Aorta de calibre normal, sin placas de ateroma o engrosamientos parietales. Troncos supra-aórticos de calibre conservado y sin hallazgos sugerentes de cambios inflamatorios. Arteria pulmonar de calibre normal. Defectos de llene en arteria segmentaria de ambos lóbulos inferiores, segmento ápico posterior del lóbulo superior izquierdo y segmento anterior de este mismo lóbulo, compatible con tromboembolismo pulmonar. La relación ventrículo derecho- ventrículo izquierdo es igual a 1, lo que sugiere sobrecarga del ventrículo derecho. En el parénquima pulmonar no se observa focos de condensación. Linfonodos mediastínicos de tamaño normal. En el abdomen la aorta es de calibre, trayecto y grosor parietal normal.

Impresión diagnóstica:
Hallazgos compatibles con tromboembolismo pulmonar. Signos sugerentes de sobrecarga ventricular derecha. No se observa hallazgos de enfermedad inflamatoria aórtica o de sus ramas.